TC de tórax
Hallazgos: Árbol tráqueo-bronquial principal permeable. Grandes vasos mediastínicos de trayecto y calibre normal. Vidrio esmerilado de predominio lóbulo medio y lóbulos inferiores, asociado a signos de fibrosis de predominio basal y posterior, caracterizados por retículo intralobulillar, bronquiectasias y bronquiolectasias por tracción. No se observa panalización No se observa derrame pleural. Numerosos linfonodos prevasculares, ventana aorto pulmonar , pretraqueales menores a 1 cms Corazón de tamaño normal. Derrame pericárdico moderado Esófago dilatado de predomino distal.
Impresión: Las alteraciones descritos son compatibles con compromiso torácico de su enfermedad de base: enfermedad pulmonar difusa con patrón de NSIP y signos de fibrosis, esófago dilatado, derrame pericardico moderado.